Tomografía computada de tórax

Hallazgos:
Atelectasia cicatricial en el lóbulo superior derecho asociado a bronquiectasias. Escasas imágenes de enfisema pulmonar. Opacidades de aspecto atelectásico basal posterior izquierdo. Calcificaciones pleurales bilaterales, que sugieren enfermedad pleural relacionada al asbesto. Derrame pleural marginal bilateral. Grandes vasos del mediastino de trayecto y calibre conservado. Placas de calcio en la pared aórtica, troncos supraaórticos y arterias coronarias. Corazón aumentado de tamaño. Pericardio sin alteraciones. Linfonodos mediastínicos e hiliares de tamaño normal. No se observan lesiones traumáticas. Cambios degenerativos de columna dorsal y articulación del hombro derecho.

Impresión diagnóstica:
Atelectasia cicatricial en el lóbulo superior derecho. Leve enfisema pulmonar. Calcificaciones pleurales bilaterales sugerentes de una enfermedad pleural relacionada al asbesto. Ateroesclerosis aórtica y coronaria. Cardiomegalia.